Informe de TC de tórax
Hallazgos: Árbol tráqueo bronquial principal permeable. Grandes vasos mediastínicos sin alteraciones, salvo algunas placas cálcicas en las paredes aórticas . Discreta elongación del arco aórtico. Pequeño nódulo de 2 mm de diámetro en el segmetno basal lateral del lóbulo inferior izquierdo. No se observa linfonodos mediastínicos aumentados de tamaño. Discreto engrosamiento de aspecto inespecifico en la cisura pleural mayor a derecha. Fina banda atelectásica en el segmento apical del lóbulo superior derecho. Imagen lítica en el pedículo izquierdo de la primera vertebra dorsal .
Impresión: Pequeño nódulo de naturaleza indeterminada en el lóbulo inferior izquierdo. Imagen lítica en el pedículo izquierdo de la primera vertebra dorsal.